Descripción de hallazgos: Árbol traqueobronquial principal permeable, con algunas secreciones en el lumen. Leve irregularidad de las paredes bronquiales centrales y bronquiectasias cilíndricas aisladas en el segmento superior del lóbulo inferior derecho. Pequeñas densidades centrolobulillares en el segmento apical del LSD, las cuales persisten sin cambios respecto a examen previo. Nódulo sólido con pequeña calcificación excéntrica de 4 mm de diámetro ubicado en el segmento basal medial del lóbulo inferior derecho, sin cambios respecto a examen previo. Corazón de tamaño normal. No se observa derrame pericárdico. Calcificaciones coronarias. No se observa derrame pleural. No se observa linfonodos mediastínicos aumentados de tamaño. Grandes vasos mediastínicos de trayecto y calibre normal. Esqueleto torácico sin lesiones destructivas.
Impresión: Nódulo pulmonar en el lóbulo inferior derecho y densidades centrolobulillares apicales derechas sin cambios respecto a examen previo. Ateromatosis coronaria.